TC DE TÓRAX
HALLAZGOS: Dispositivo marcapaso en celular subcutáneo de la región pectoral izquierda, con cables continuos, cuyos extremos se ubican en aurícula y ventrículo derechos. Vía venosa yugular derecha con su extremo en vena cava superior. Tráquea y vía aérea principal permeable. Foco de condensación lobulillar en el lobulo superior izquierdo. Algunas finas opacidades lineales en segmentos basales, de aspecto atelectásico. Nódulo pulmonar poligonal de 4 mm. en el segmento lateral del lóbulo medio. Nódulo pulmonar de 6 mm. en el segmento medial del lóbulo medio. adosado a un vaso Dos nódulos de 6 mm. en el segmento basal lateral del lóbulo inferior izquierdo. No se observa derrame pleural o neumotórax. No se identifican linfonodos mediastínicos aumentados de tamaño. Grandes vasos mediastínicos de trayecto y calibre normal. Nefrograma estriado bilateral .
IMPRESIÓN: Pequeños nódulos pulmonares bilaterales de naturaleza indeterminada. Foco de condensación lobulillar en el lobulo superior izquierdo. El nefrograma estriado es un hallazgo inespecifico que puede traducir nefropatia medica.